TC de tórax
Hallazgos: Se obtiene contraste adecuado de arteria pulmonar y aorta. No se observa imágenes de trombo en territorio de arteria pulmonar. No se observa imagen de disección aórtica ni hematoma intramural. Puentes aorto coronarios permeables. Árbol tráqueo-bronquial principal permeable. Variante anatómica del árbol bronquial (isomerismo bronquial izquierdo y pequeño bronquio accesorio para el segmento posterior del lóbulo superior derecho). Pulmones bien insuflados, sin imágenes de condensación ni nódulos. No se observa derrame pleural. No se observa linfonodos mediastínicos aumentados de tamaño. Corazón de tamaño normal.
Impresión: Examen negativo para tromboembolismo pulmonar y patología aórtica aguda.